TOMOGRAFÍA COMPUTADA DE TÓRAX
HALLAZGOS: Árbol traqueo - bronquial principal permeable, con algunas secreciones en los bronquios principales. Engrosamiento de las paredes bronquiales. Tenues opacidades reticulares y lineales periféricas asociadas a bronquiolectasias por tracción, de predominio hacia los lóbulos inferiores, sin panalización y opacidades en vidrio esmerilado de distribución parcheada, de predominio peribroncovascular central. Esto se acompaña de un patrón en mosaico bilateral que en las adquisiciones espirativas sugiere atrapamiento aéreo. Todos estos hallazgos no presentan ninguna variación respecto a examen previo. Pequeños nódulos pulmonares de 3 mm, en el segmento apical del lóbulo superior derecho (imágenes 62 y 85). No se observa nódulos pulmonares sospechosos. Escasas imágenes de enfisema paraseptal y centrolobulillar bilaterales. Superficies pleurales y pericárdica sin alteraciones. Grandes vasos mediastínicos de trayecto y calibre conservados. Algunos linfonodos mediastínicos, no mayores de 10 mm. Esqueleto torácico sin que lesiones traumáticas ni infiltrativas evidentes.
IMPRESIÓN: Enfermedad pulmonar difusa con elementos de fibrosis, con patrón inconsistente con UIP. Por sus características, entre los diagnósticos diferenciales considerar neumonitis por hipersensibilidad.